TC de tórax

Descripción de hallazgos:
Árbol traqueo bronquial permeable. Secreciones en el lumen de la tráquea. Engrosamiento difuso leve de las paredes bronquiales y algunas impactaciones mucosas en la vía aérea distal de los lóbulos inferiores. Nódulos sólidos en segmento basal posterior del lóbulo inferior izquierdo (imagen 215) y basal anterior del lóbulo inferior derecho (imagen 204) de 7 mm. Nódulo de 5 mm sólido en el segmento basal posterior del lóbulo inferior derecho (imagen 140). Otras densidades nodulares menores de 4 mm en el segmento basal posterior del lóbulo inferior y izquierdo. Focos de condensación de distribución periférica, peribroncovasculares, en los segmentos anterior del lóbulo superior derecho, apicoposterior del lóbulo superior izquierdo y en lóbulos inferiores, mayor a derecha, este último con respeto subpleural. Leve enfisema pulmonar paraseptal. Mínimo retículo subpleural bilateral. Derrame pleural laminar derecho. Corazón de tamaño normal. Grandes vasos mediastínicos de trayecto normal. El tronco de la arteria pulmonar mide 30 mm. Leve dilatación de la pared lateral izquierda del arco aórtico, el vaso alcanza un diámetro de 32 mm a este nivel. Ateromatosis aórtica, vasos supraaórticos y coronaria, con placas hipodensas de superficie ulcerada en la aorta descendente. Placa hipodensa que determina estenosis de al menos un 50% del origen de la arteria subclavia izquierda. No observo linfonodos mediastínicos mayores a 10 mm. Algunos linfonodos hiliares derechos de hasta 8 mm. Esqueleto torácico con lesiones osteblásticas difusas. Espondilosis dorsal. No se observa fracturas.

Impresión:
Focos de condensación bilaterales, que pueden ser de origen inflamatorio - infeccioso o corresponder a neumonía organizada. Nódulos pulmonares en los lóbulos inferiores de naturaleza indeterminada. Compromiso osteoblástico difuso compatible con implantes secundarios. Derrame pleural laminar derecho. Ateromatosis aórtica, de vasos supraaórticos y coronaria, con leve dilatación aneurismática del arco aórtico y compromiso mayor del 50% de origen de la arteria subclavia izquierda. Mínimo enfisema pulmonar.